Informe de TC de tórax

Descripción de hallazgos:
Árbol traqueo-bronquial principal permeable. Focos de condensación de distribución periférica que comprometen ambos lóbulos inferiores. Bandas atelectásicas lineales basales derechas. Superficies pleurales y pericardio sin alteraciones. Corazón de tamaño normal. Grandes vasos mediastínicos de trayecto y calibre normales. No se observan linfonodos mediastínicos mayores a 10 mm. Esqueleto torácico sin lesiones.

Impresión:
Hallazgos sugerentes de neumonía por COVID-19.